HALLAZGOS:
Árbol tráqueo-bronquial principal permeable. Grandes vasos mediastínicos de trayecto y calibre normal. Pulmones adecuadamente insuflados. Persisten bronquiectasias cilíndricas con impactación mucosa en lóbulo medio, lingula y lóbulo inferior izquierdo asociado a cambios de aspecto cicatricial en parénquima pulmonar adyacente. Han aumentado las opacidades peribronquiales y han evolucionado a focos de relleno alveolar preferentemente en língula y lóbulo inferior izquierdo, algunos de morfología nodular. No se observa derrame pleural. No se observa linfonodos mediastínicos aumentados de tamaño. Corazón de tamaño normal.

IMPRESIÓN:
Bronquiectasias en segmentos descritos asociado a impactación mucosa de la vía aérea con focos de relleno alveolar en la língula y lóbulo inferior izquierdo que puede corresponder a un compromiso infeccioso sobreagregado o ser manifestación de su vasculitis.